DESCRIPCIÓN DE HALLAZGOS:
Árbol tráqueo bronquial principal permeable. No se observan focos de condensación. Bandas parenquimatosas bibasales, de aspecto cicatricial. En el segmento apical del lóbulo superior izquierdo, se identifica nódulo sólido, bien definido, de 7 mm (imagen 106) sin cambios significativos en su tamaño respecto a estudio previo. Nódulo de 2 mm en el segmento basal posterior del lóbulo inferior derecho (imagen 264), presente en estudio previo, sin cambios. Nódulo basal derecho calcificado, de 4 mm, presente en estudio previo, sin significado patológico. No han aparecido nuevos nódulos en el parénquima pulmonar. Corazón de tamaño conservado. Pericardio sin variaciones. Grandes vasos mediastínicos de trayecto y calibre conservado. Placas de ateroma calcificadas en vasos supraaórticos, aorta y arterias coronarias. No se observa lesiones óseas traumáticas ni destructivas. Glándula tiroides de tamaño aumentado y con nódulos, sin variaciones.

IMPRESIÓN:
Control de nódulos pulmonares, sin variación respecto a estudio disponible de enero de 2016. Ateromatosis cálcica aortocoronaria y de vasos supra aórticos. Bocio multinodular.